Tomografía computada de tórax
Descripción de hallazgos: Examen técnicamente adecuado, con buena opacificación de la arteria pulmonar y sus ramas. No se observan defectos de llene en el árbol arterial pulmonar compatibles con trombos. Tronco de la arteria pulmonar de 26 mm de diámetro. Cámaras cardiacas de tamaño conservado, con relación VD/VI < 1. Sin derrame pericárdico. Stent en arteria DA. Grandes vasos mediastínicos sin alteraciones. Ateromatosis mixta. Adenopatía paratraqueal derecha inferior de 10 mm. Árbol traqueo-bronquial principal permeable. Se identifican múltiples focos de vidrio esmerilado periféricos ubicados en todos los lóbulos pulmonares de predominio en el segmento basales bilaterales. Enfisema paraseptal leve y centrolobulillar moderado. Engrosamiento septal irregular de predominio periférico en lóbulos superiores y segmentos basales de ambos lóbulos inferiores. Nódulo sólido de contornos espiculados en el lóbulo medio de 4 mm (imagen 203) Cambios degenerativos de columna vertebral.
Impresión diagnóstica: Examen sin evidencias de tromboembolismo pulmonar. Focos en vidrio esmerilado altamente sugerentes de neumonía por covid. Enfisema pulmonar. Nódulo sólido en lóbulo medio. Signos de fibrosis pulmonar inicial. Adenopatía paratraqueal derecha.